TC de tórax
Descripción de hallazgos: Árbol tráqueo-bronquial principal permeable. Grandes vasos mediastínicos de trayecto y calibre normal. Pulmones bien insuflados, sin sombras de condensación ni nódulos. Leve derrame pleural izquierdo. No se observa linfonodos mediastínicos aumentados de tamaño. Linfonodos cervicales bajos izquierdos prominentes. Corazón de tamaño normal.
Impresión diagnóstica: Leve derrame pleural izquierdo.